DESCRIPCIÓN DE HALLAZGOS:
Vía aérea principal permeable. No se observa focos de condensación. Enfermedad pulmonar difusa caracterizada por bronquiolectasias por tracción de distribución periférica, opacidades reticulares y engrosamiento septal, sin gradiente craneocaudal, además de algunas bronquiectasias por tracción en el lóbulo superior derecho, lóbulo medio y, en menor medida, en el lóbulo inferior derecho. Esto se acompaña de un patrón de atenuación en mosaico bilateral, con vidrio esmerilado parcheado y algunos lobulillos de atrapamiento aéreo. No se observa panalización. No se identifica derrame pleural. El tronco arterial pulmonar mide 32 mm. Restantes vasos mediastínicos de calibre conservado. Calcificaciones parietales aórticas. Corazón de tamaño normal. No se observa derrame pericárdico. Linfonodos mediastínicos menores de 10 mm, algunos calcificados en el hilio izquierdo. Pequeña hernia hiatal por deslizamiento. En la región paratraqueal derecha, a la altura del arco aórtico, se observa una lesión con densidad de agua, bien delimitada, homogénea, que mide aproximadamente 40 x 20 mm en su mayores dimensiones en el plano axial y que no presenta alteraciones del tejido adiposo adyacente. Esqueleto torácico sin lesiones infiltrativas.

IMPRESIÓN DIAGNÓSTICA:
Enfermedad pulmonar difusa con elementos de fibrosis, con patrón inconsistente con UIP. Por sus características, puede corresponder a una neumonitis por hipersensibilidad crónica. Dilatación de la arteria pulmonar. Hernia hiatal. Ateromatosis aórtica. Lesión de aspecto quístico en mediastino medio a derecha, que puede corresponder a un quiste de duplicación o a quiste pericárdico.